TC de tórax
Descripción de hallazgos: Árbol traqueo-bronquial principal permeable. Pulmones adecuadamente insuflados, sin imágenes de condensación. Se identifica múltiples nódulos sólidos en ambos campos pulmonares, de mayor tamaño de 22 mm en el segmento anterior del lóbulo superior derecho (imagen 101). Superficies pleurales y pericardio sin alteraciones. Corazón de tamaño normal. Grandes vasos mediastínicos de trayecto y calibre normales. Conglomerado de adenopatías hiliares derechas de hasta 3 cm. Esqueleto torácico sin lesiones traumáticas ni infiltrativas evidentes. Leve
Impresión diagnóstica: Implantes secundarios pulmonares y adenopatías hiliares de primario conocido.